Tomografía computada de tórax
Descripción de hallazgos: Árbol traqueo-bronquial principal permeable. No se observa focos de condensación ni nódulos pulmonares sospechosos. Superficies pleurales y pericardio sin alteraciones. Corazón de tamaño normal. Grandes vasos mediastínicos de trayecto y calibre normales. No se observan linfonodos mediastínicos aumentados de tamaño. Esófago con leve a moderada cantidad de contenido líquido que se extiende hasta su porción proximal. Esqueleto torácico sin lesiones.
Impresión diagnóstica: Examen sin evidencia de diseminación de primario conocido.